TC DE TÓRAX

HALLAZGOS:
Tráquea y bronquios fuentes permeables. Tubo traqueal con extremo a 41 mm de la carina. Condensación y atelectasia de los lóbulos inferiores y de parte de los lóbulos superiores, sin variaciones significativas. Moderado derrame pleural bilateral de similar cuantía que en examen previo. No se observa neumotórax. Grandes vasos mediastínicos de calibre normal. Finas calcificaciones parietales aórticas. Corazón de tamaño conservado. Líquido pericárdico laminar. Linfonodos paratraqueales inferiores derechos, paracardicos derechos, periesofágicos y retrocrurales de hasta 11 mm. Catéter venoso central izquierdo con extremo en vena braquiocefálica izquierda. Imagen de sonda endoluminal en esófago cervical.

IMPRESIÓN:
Condensación y atelectasia de los lóbulos inferiores y parte de los lóbulos superiores sin cambios significativos. Moderado derrame pleural bilateral, sin variaciones. Linfonodos mediastínicos levemente aumentados de tamaño.